Descripción de hallazgos: Árbol traqueo-bronquial principal permeable. No se observan focos de condensación ni nódulos sospechosos. Atelectasia subsegmentaria bibasales. No se observa derrame pleural. Corazón de tamaño normal. Superficie pericárdica sin alteraciones. Grandes vasos mediastínicos de trayecto y calibre normales, permeables. No se observan linfonodos mediastínicos aumentados de tamaño. En el esqueleto torácico no se observan lesiones óseas destructivas.
Impresión: Estudio sin hallazgos significativos.